TC de tórax

Hallazgos:
Se logra una adecuada representación del territorio arterial pulmonar. Grandes vasos mediastínicos de trayecto y calibre normal. Tronco de arteria pulmonar mide 28mm de diámetro, sin evidencia de defecto de llenado sugerente de trombo. Árbol tráqueo-bronquial principal permeable. Pulmones bien insuflados, sin sombras de condensación ni nódulos. Atelectasia subsegmentaria basal posterior izquierda. No se observa derrame pleural. No se observa linfonodos mediastínicos aumentados de tamaño. Corazón de tamaño normal. Signos de espondilosis dorsal.

Impresión diagnóstica:
Examen negativo para TEP